Tomografía computada de tórax

Hallazgos:
Tráquea y bronquios permeables. Leve engrosamiento de paredes bronquiales. No se observan focos de condensación ni nódulos mayores de 3 mm. Superficies pleurales normales, sin derrame. Aorta torácica y arteria pulmonar de calibre conservado. Corazón de tamaño normal. No se observan adenopatías hiliares o mediastínicas. No se identifican lesiones óseas.

Impresión:
Examen sin hallazgos sugerentes de diseminación en el tórax.